TC de tórax
Hallazgos: Examen técnicamente adecuado, con buena opacificación de la arteria pulmonar y sus ramas. Defecto de llenado parcial de la rama para el segmento superior del lóbulo inferior derecho, compatible con trombo. Tronco de la arteria pulmonar de 26 mm de diámetro. Cámaras cardiacas de tamaño conservado, con relación VD/VI < 1. Calcificación de arterias coronarias. Grandes vasos mediastínicos de trayecto y calibre normales. Ateromatosis aórtica. Adenopatías prevasculares, paraaótica, subcarinales e hiliares, de hasta 13 mm. Superficies pleurales y pericardio sin alteraciones. Árbol traqueo-bronquial principal permeable. Pulmones adecuadamente insuflados. Múltiples focos parcheados de condensaciones y de opacidades en vidrio esmerilado que comprometen todos los segmentos pulmonares, de predominio en segmentos posteriores. Esqueleto torácico sin lesiones traumáticas ni infiltrativas evidentes.
Impresión: Tromboembolismo pulmonar agudo de una rama segmentaria a derecha, sin signos de sobrecarga ventricular. Hallazgos tomográficos altamente sugerentes de neumonía por COVID-19. Adenopatías mediastínicas e hiliares. Ateromatosis aortocoronaria.